TC DE TÓRAX

DESCRIPCIÓN DE HALLAZGOS:
Árbol traqueo-bronquial principal permeables, con algunas secreciones bronquiales en su pared. Opacidades reticulares intralobulillares periféricas en lóbulo inferiores asociado a bronquiolectasias por tracción. Enfisema centrolobulillar y paraseptal de mayor predominio en los lóbulos inferiores. Bronquiectasias cilíndricas en los lóbulos inferiores. Bandas atelectasicas subsegmentarias en los segmentos basales posteriores. Quiste pulmonar en el segmento basal anterior del lóbulo inferior derecho, mide 13 mm (imagen 229). No se observan imágenes de condensación. No se observan nódulos pulmonares sospechosos. Superficies pleurales y pericardio sin alteraciones. No se observa derrame pleural. Corazón de tamaño normal. Aorta elongada, con placas de ateroma calcificadas a nivel del arco aórtico y vasos supraaórticos. Esqueleto torácico sin lesiones traumáticas ni infiltrativas evidentes. Hernia diafragmática posterior bilateral, con contenido adiposo.

IMPRESIÓN:
Examen sin hallazgos de diseminación secundaria torácica. Signos de enfermedad pulmonar intersticial leve con elementos de fibrosis. Enfisema pulmonar y bronquiectasias cilíndricas que podría estar en el contexto de enfermedad de la vía aérea. Ateromatosis cálcica en aorta y vasos supraaorticos.